Informe de TC de tórax
Descripción de hallazgos: En ambos campos pulmonares, se observan múltiples focos de condensación, algunos confluentes, de predominio central. Bronquiectasias cilíndricas de pared engrosada distribuidas en ambos pulmones, de mayor cuantía que en examen previo. Grandes vasos de configuración y calibre conservado. Corazón de tamaño normal. No se observan linfonodos hiliares o mediastínicos aumentados de tamaño.
Impresión: Los hallazgos descritos son compatibles con neumonia multifocal. Considerar dentro de los diagnósticos diferenciales una neumonia intersticial. Bronquiectasias bilaterales.